HALLAZGOS: Árbol traqueo-bronquial principal permeable. Dilatación bronquial cilíndrica en el lóbulo medio. Pulmones adecuadamente insuflados, sin imágenes de condensación. Se observan algunos nódulos pulmonares no mayores a 3 mm. Pequeñas opacidades de base pleural apicales bilaterales, de aspecto cicatricial. Pequeñas banda atelectásicas subsegmentaria basal izquierda Superficies pleurales y pericardio sin alteraciones. Corazón de tamaño normal. Leve ateromatosis parietal cálcica de arterias coronarias. Grandes vasos mediastínicos de trayecto y calibre normales. Como variante anatómica se observa un origen común del tronco braquiocefalico derecho y la arteria carótida común izquierda (origen bovino). Placas ateromatosas parietales calcicas a nivel del arco aortico, origen vasos supraaorticos y arteria carótida común izquierda en su porción visible. Se aprecia engrosamiento parietal circunferencial segmentario del esófago distal, con dilatación hacia proximal y que se extiende aproximadamente desde la unión del tercio medio y distal hasta la unión esófago-gástrica, la que también se encuentra comprometida. Mide 10,5 cm de extensión aproximadamente. Se observa aumento de la densidad del tejido adiposo periesofagico, asociado a pequeñas adenopatías adyacentes, de hasta 13 mm de diámetro mayor. La lesión contacta con la pared de la aorta sin evidente invasión. También se observan adenopatías hiliares bilaterales, las que presentan pequeñas calcificaciones en su espesor y miden hasta 16 mm de diámetro mayor. Esqueleto torácico sin lesiones.
IMPRESIÓN: Engrosamiento parietal del esófago distal, con compromiso de la unión esófago-gástrica, de aspecto neoplásico. Pequeñas adenopatías periesofágicas e hiliares. Bronquiectasias aisladas en el lóbulo medio. Pequeños nódulos pulmonares de naturaleza indeterminada, posiblemente un hallazgo benigno.